Tomografía computada de tórax
Hallazgos: Árbol tráqueo-bronquial principal permeable. Grandes vasos mediastínicos de trayecto y calibre normales. Aorta ascendente mide 36mm, y su porción descendente mide 29mm. Extensa calcificación aortica, coronaria y de troncos supraaórticos. El tronco de arteria pulmonar mide 25mm. Pulmones bien insuflados, sin imágenes de condensación. Escasas imágenes de enfisema paraseptal bilateral. Tenues opacidades reticulares y en vidrio esmerilado, de predominio basal y periférico, con bronquiolectasias, sin panalización. Nódulo en vidrio esmerilado de 19 mm, con área sólida 4mm y broncograma aéreo, ubicado en segmento apicoposterior de LSI, que según informes previos media 10 mm en marzo y 16mm en septiembre. No se observa derrame pleural. No se observa linfonodos mediastínicos aumentados de tamaño. Corazón aumentado de tamaño, con crecimiento biauricular. Suturas metálicas de esternotomía continuas y puentes coronarios en arterias coronarias. Imagen hipodensa hepática izquierda de 12 mm, de aspecto quístico. Nódulo hipodenso suprarrenal derecho de 10 mm (2UH). Quiste renal izquierdo de 7.8 cm con calcificaciones parietales.
Impresión: Nódulo pulmonar izquierdo mixto persistente sospechoso de malignidad. Signos de enfermedad pulmonar difusa con elementos de fibrosis y enfisema pulmonar. Nódulo suprarrenal derecho con los caracteres de un adenoma. Cardiomegalia. Aterosclerosis aórtica, de troncos supraaórticos y coronaria.